Informe de TC de tórax
Hallazgos: Vía aérea principal permeable. No se observa imágenes de condensación ni nódulos sospechosos. Engrosamiento reticular periférico sin gradiente cefalocaudal, con bronquiolectasias por tracción e incipiente panalización en la base izquierda. Vidrio esmerilado peribroncovascular parcheado de predominio en lóbulos superiores. No se observa atrapamiento aéreo cortes en espiración. Superficies pleurales y pericardio sin alteraciones. Tronco de arteria pulmonar dilatado, de 37 mm de diámetro. Aorta de calibre conservado, con algunas placas calcificadas en la raíz. Corazón de tamaño conservado. No se observa linfonodos mediastínicos mayores de 10 mm. No se observan lesiones óseas destructivas en el esqueleto torácico.
Impresión: Enfermedad pulmonar difusa con elementos de fibrosis, con patrón no UIP. Entre los diagnósticos diferenciales considerar enfermedad colágeno - vascular y neumonitis por hipersensibilidad. Signos de hipertensión pulmonar.